Informe de TC de tórax
Hallazgos: Artefacto por movimiento respiratorio. Adecuado contraste de la arteria pulmonar y sus ramas, no se identifica defectos de llene sugerentes de trombos. Tronco arterial pulmonar aumentado de calibre hasta 36 mm. Corazón globalmente aumentado de tamaño, con relación VD/VI levemente mayor de 1. No se observa derrame pericárdico significativo. Aorta torácica de calibre normal, permeable. Linfonodos mediastínicos paratraqueales inferiores derechos, paraaórticos, subaórticos e hiliares bilaterales aumentados de tamaño hasta 13 mm, de leve mayor tamaño que en examen previo. Ha aparecido leve derrame pleural bilateral, mayor a derecha. Pequeño neumotórax loculado anterior y superior derecho, conocido y sin cambios. Vía aérea principal permeable. Al compromiso fibrosante pulmonar peribroncovascular bilateral conocido se ha agregado vidrio esmerilado difuso en el segmento anterior del lóbulo superior izquierdo. Puente óseo entre el quinto y sexto arcos costales anteriores derechos. No se observa lesiones óseas destructivas.
Impresión diagnóstica: Sin evidencias de tromboembolismo pulmonar. Aparición de vidrio esmerilado difuso en el lóbulo superior izquierdo, que puede ser de origen inflamatorio. Derrame pleural bilateral. Leve aumento de tamaño de las adenopatías hiliares y mediastínicas. Resto sin cambios significativos.